Informe de TC de tórax

Descripción de hallazgos:
Tráquea y bronquios principales permeables. No se observan imágenes de consolidación ni nódulos sospechosos. Enfisema paraseptal leve en ambos lóbulos superiores. Superficies pleurales y pericardio sin alteraciones. Corazón de tamaño normal. Grandes vasos mediastínicos de trayecto y calibre normales. No se observan linfonodos mediastínicos aumentados de tamaño. Reservorio de quimioterapia subcutáneo en pared torácica superior derecha, extremo distal del catéter en vena cava superior. Esqueleto torácico sin lesiones traumáticas ni infiltrativas evidentes.

Impresión:
Examen sin evidencia de diseminación a nivel torácico, ni cambios significativos con respecto a estudio previo.